TC de tórax

Hallazgos:
Árbol tráqueo-bronquial principal permeable. Engrosamiento de las paredes bronquiales bilateral. Múltiples opacidades nodulares pulmonares en vidrio esmerilado bilaterales, de distribución difusa. Pequeño focos de relleno alveolar periférico en lóbulos superior derecho y basal izquierdo. Algunos nódulos pulmonares bilaterales menores de 4 mm. No se observa derrame pleural ni neumotórax. Grandes vasos mediastínicos de trayecto y calibre normales, con algunas placas de ateroma parietales aórticas parcialmente calcificadas. Linfonodos mediastínicos de tamaño normal. Corazón de tamaño normal. Nódulo heterogéneo tiroideo izquierdo de 19 mm.

Impresión:
Hallazgos compatibles con enfermedad bronquiolar asociada al tabaco. Pequeños focos periférico de relleno alveolar, inespecífico, posiblemente inflamatorios. Pequeños nódulos pulmonares bilaterales de naturaleza indeterminada. Ateromatosis cálcica aórtica. Nódulo tiroideo izquierdo.